Hallazgos: Bronquiectasias bilaterales, comprometiendo todo los lóbulos. Impactación mucosa de aquellas de los lóbulos inferiores, algunas con signos de compromiso del parénquima pulmonar adyacente. Foco de condensación en el lóbulo inferior izquierdo. Imágenes sugerentes de enfisema panacinar en el lóbulo inferior derecho y segmento lingular inferior. Tráquea y bronquios principales permeables. Esófago dilatado y con contenido en su lumen. Cámaras cardíacas de tamaño normal. Pericardio fino. Arteria aórtica y coronaria. Linfonodos mediastínicos discretamente aumentados de tamaño
Impresión: Hallazgos compatibles con neumonía por aspiración. Bronquiectasias bilaterales con signos sugerentes de sobreinfección. Dilatación esofágica. Enfisema de aspecto panacinar en las bases.